Hallazgos:
Drenaje pleural izquierdo con su extremo distal en el tercio medio a la altura de la carina. Drenaje pleural derecho con su extremo distal en el tercio superior. Densidades reticulares subgerentes de fibrosis pulmonar en ambos pulmones, asociado a imágenes de enfisema. Neumomediastino. Ascenso gástrico. Pequeña colección retrotraqueal superior izquierdo, adyacente al estómago ascendido de aproximadamente 2 x 2.5 cm de diámetro. Drenaje mediastínico en el espacio prevascular. Derrame pleural bilateral de leve a moderada cuantía. Foco de condensación en ambos lóbulos inferiores posiblemente por fenómenos atelectásicos. Cámaras cardiacas de tamaño dentro de rangos normales. Sonda en el estomago ascendido, avanzada hasta abdomen. Derrame pleural derecho de leve a moderada cuantía y derrame pleural izquierdo de escasa cuantía. Línea venosa subclavia derecha con su extremo distal en vena cava superior.